TC de tórax
Descripción de hallazgos: Árbol tráqueo-bronquial principal permeable. Signos de hipoinsuflación y presencia de artefactos de movimiento respiratorio, lo que limita la evaluación de los segmentos basales. No se observa focos de condensación. Atelectasias subsegmentarias bibasales. Nódulo calcificado en el segmento ápico-posterior del lóbulo superior izquierdo, de 6 mm, benigno. Corazón aumentado de tamaño a expensas de la aurícula izquierda. Ateromatosis cálcica de arterias coronarias. No se observa derrame pleural. Pericardio sin alteraciones. El tronco de la arteria pulmonar mide 23 mm de diámetro. El resto de grandes vasos mediastínicos es de calibre y trayecto normales. Ateromatosis cálcica de aorta y troncos supraaórticos. Masa con densidad partes blandas hipovascular retrocrural de aproximadamente 43 x 32 mm en el plano axial. Otras dos masas más pequeña de similares características en el mediastino superior prevascular de aproximadamente 35 x 24 mm, contactando la tráquea y el esófago y en la región supraclavicular izquierda de 32 x 22 mm. Masa de partes blandas que impresiona corresponder a conglomerado de adenopatías en la región cervical inferior izquierda, que determina desplazamiento de las estructuras vasculares cervicales inferiores y subclavias izquierdas, caracterizada en tomografía de cuello. Esqueleto torácico sin lesiones traumáticas ni destructivas evidentes.
Impresión: Masas de partes blandas retrocrural, supraclavicular izquierda y mediastínica superior, que puede estar en contexto de diagnóstico de referencia. Ateromatosis cálcica aorto-coronaria. Cardiomegalia.